Informe de TC de tórax

Hallazgos:
Árbol tráqueo-bronquial principal permeable. No observo focos de condensación ni nódulos pulmonares mayores a 5 mm. Leve enfisema paraseptal en los lóbulos superiores. No observo derrame pleural. Corazón de tamaño normal. No observo derrame pericárdico. Grandes vasos mediastínicos de calibre y trayecto conservados. No observo linfonodos mediastínicos, hiliares ni axilares aumentados de tamaño. Esqueleto torácico sin lesiones traumáticas ni infiltrativas evidentes.

Impresión:
Leve enfisema pulmonar.